Hallazgos: Árbol tráqueo-bronquial principal permeable. Tubo endotraqueal a 3 cm de la carina Tubo de drenaje pleural derecho Dos tubos de drenaje en cavidad abdominal Extensas áreas de vidrio esmerilado con engrosamiento septal y focos relleno alveolar que compromete el campo pulmonar derecho. Derrame pleural bilateral, organizado a izquierda con áreas de condensación y parénquima pulmonar atelectasico en lóbulo inferior, derrame en la cisura mayor derecha. Banda atelectásica apical izquierda. No se observan nódulos pulmonares. Corazón de tamaño normal. Leve derrame pericardico. Grandes vasos mediastínicos de trayecto y calibre normal. Tronco de la arteria pulmonar mide 28 mm, Aorta ascendente de 27 mm y aorta descendente de 21 mm. Defectos de llene compatibles con trombos parcialmente oclusivos de dos ramas segmentarias, una en LID y otra en LSD. Adenopatias mediastinicas paratraqueales derechas y subcarinales aumentadas de tamaño hasta 10 mm. Prótesis mamarias.
Impresión: Neumonia multifocal bilateral, con extenso campo derecho. Tromboembolismo de ramas segmentarias, sin signos de sobrecarga del VD. Derrame pleural izquierdo organizado. Derrame pleural derecho. Atelectasia lóbulo inferior izquierdo. Adenopatias mediastinicas